HALLAZGOS:
Reservorio de quimioterapia en región pectoral derecha, con extremo distal de catéter en vena cava superior. Nódulos tiroideos bilaterales sin cambios respecto a examen anterior. Árbol traqueobronquial principal permeable. Pulmones adecuadamente insuflados, no se observa imágenes de condensación. Nódulo de 3 mm en segmento basal posterior de lóbulo inferior derecho (imagen 194) sin cambios respecto a examen previo. No se observa otros nódulos mayores a 4 mm. Superficies pleurales y pericárdicas sin alteraciones. Corazón de tamaño normal. Grandes vasos mediastínicos de trayecto y calibre normales. No se observan linfonodos mediastínicos aumentados de tamaño. Esqueleto torácico sin lesiones traumáticas ni infiltrativas.

IMPRESIÓN DIAGNÓSTICA:
Pequeño nódulo pulmonar basal derecho sin cambios respecto a examen anterior. Nódulos tiroideos sin cambios respecto a examen previo.